TOMOGRAFÍA COMPUTADA DE TÓRAX
HALLAZGOS: Arbol traqueo bronquial principal permeable. Derrame pleural derecho, de 6 cm de espesor, con realce lineal de las dos hojas de la pleura y disminución de volumen del hemitorax derecho asociado a retraccion de la grasa extrapleural, aspecto de empiema crónico. Atelectasia pasiva del pulmón adyacente. Corazón levemente aumentado de tamaño. Tronco de la arteria pulmonar dilatado hasta 25 mm. Ateromatosis aortica . Ganglios para aórticos, menores de 10 mm. Linfonodos subcarinales e hiliares derechos, calcificados. No se observa lesiones óseas traumáticas ni destructivas. Quiste renal derecho.
IMPRESIÓN DIAGNÓSTICA: Empiema crónico derecho. Ateromatosis aórtica.